TOMOGRAFÍA COMPUTADA DE TÓRAX

DESCRIPCIÓN DE HALLAZGOS:
Examen técnicamente adecuado, logrando buena opacificación de la arteria pulmonar y de sus ramas. No observo defectos de llene en el árbol arterial pulmonar compatibles con trombos. Tronco de la arteria pulmonar de 29 mm. de diámetro. Cámaras cardíacas de tamaño conservado, con relación VD/VI menor de 1. Grandes vasos mediastínicos sin alteraciones. Algunas calcificaciones parietales en arco aórtico y en origen de la arteria subclavia izquierda. Árbol tráqueo bronquial principal permeable. Finas opacidades reticulares, vidrio esmerilado, bronquiolectasias por tracción y leve panal de predominio basal, compatibles con enfermedad intersticial fibrosa, sin cambios con respecto a examen del 24 de junio del 2015. Engrosamiento peribronquial en las regiones basales, sin mayores cambios. Han regresado parcialmente los nódulos con atenuación en vidrio esmerilado centrolobulillares en la base pulmonar derecha. No han aparecido otros nódulos o focos de condensación. No se observa derrame pleural. Aplastamiento del cuerpo vertebral de T11.

IMPRESIÓN:
Examen sin evidencias de tromboembolismo pulmonar actual. Enfermedad pulmonar fibrosa y pequeñas bronquiectasias basales sin cambios. Nódulos pulmonares sin variaciones. Disminución de los cambios inflamatorios basales derechos a comparar con estudio anterior.